TC de tórax
Hallazgos: Arbol traqueobronquial principal permeable. Actualmente no se observa tubo endotraqueal. En el parénquima pulmonar se observa importante regresión de los focos de condensación de los segmentos posteriores de ambos lóbulos inferiores. El foco de condensación - vidrio esmerilado de los segmentos lingulares actualmente se encuentra mejor delimitado y de menor extensión. El foco apical derecho inicial prácticamente ha desaparecido en este estudio, sin embargo han aparecido nuevos focos de condensación que comprometen gran parte del lóbulo superior derecho y lóbulo medio, de distribución peribronquial y subpleural a la cisura menor, asociados a pérdida de volumen. El lóbulo inferior derecho también muestra algunos focos de aumento de la densidad en vidrio esmerilado y otros de condensación. Ha aumentado el derrame pleural derecho, el que muestra una distribución gravitatorio dependiente sin captación ni engrosamiento pleural. Tubo de drenaje pleural con su extremo distal en la base izquierda. Minimo neumotórax izquierdo residual en cisura menor y hacia el aspecto anterior de la língula donde se observan algunos niveles hidroaéreos. Enfisema subcutáneo izquierdo en relación al tubo. Catéter venoso subclavio derecho con su extremo distal en la aurícula derecha. Vasos mediastínicos de calibre y trayecto conservado. No se observan adenopatías mediastínicas. Cámaras cardiacas de tamaño normal.
Impresión: Control de neumonía bibasal que muestra regresión de los focos de condensación iniciales. Nuevos focos de condensación en el lóbulo superior derecho y lóbulo medio que plantean el diagnóstico diferencial entre focos de origen infeccioso y una neumonia organizada secundaria. Aumento del derrame pleural derecho, el que no muestra signos de organización.